Informe de TC de tórax
Hallazgos: Vía aérea principal permeable, con secreciones en el lumen de la tráquea. Engrosamiento difuso de las paredes bronquiales y aumento del diámetro anteroposterior de la tráquea. No se observa focos de condensación. Extenso enfisema pulmonar bilateral. No se observa nódulos pulmonares de carácter sospechoso. Tampoco se observa derrame pleural. Aorta torácica permeable, sin flap de disección ni hematoma intramural, la raíz aórtica de calibre normal. Dilatación del arco aórtico proximal, con diámetros de 40 x 45 mm. El diámetro máximo que alcanza la aorta descendente torácica es de 34 mm. La aorta presenta extenso compromiso ateromatoso de predominio hipodenso, de superficie ulcerada Oclusión por placa hipodensa del segmento proximal de la arteria subclavia izquierda, con extensión de 22 mm, la que se encuentra permeable hacia distal. Corazón de tamaño aumentado, con dilatación de las cámaras izquierdas y aumento de grosor de la pared del VI. No se observa derrame pericárdico. Calcificaciones en arterias coronarias. No se observa adenopatías. Esqueleto torácico sin lesiones infiltrativas.
Impresión: Aneurisma del arco aórtico. Extensa enfermedad ateromatosa aórtica, con placas de superficie vulnerable difusas y oclusión del segmento proximal de la arteria subclavia izquierda. Dilatación de cámaras cardíacas izquierdas e hipertrofia ventricular izquierda. Ateromatosis coronaria. Extenso enfisema pulmonar.